Informe de TC de tórax
Hallazgos: Examen técnicamente adecuado, con buena opacificación de la arteria pulmonar y sus ramas. No se observan defectos de llene en el árbol arterial pulmonar compatibles con trombos. Tronco de la arteria pulmonar de 26 mm de diámetro. Cámaras cardiacas de tamaño conservado, con relación VD/VI < 1. Grandes vasos mediastínicos de trayecto y calibre conservado. Placas ateromatosas hipodensas en aorta y vasos supraaórticos, algunas parcialmente calcificadas. No se observan linfonodos mediastínicos aumentados de tamaño. Linfonodos subcarinales e hiliares derechos calcificados. No se identifica derrame pleural ni pericárdico. Pequeñas hernias de Bochdalek bilaterales con protrusión de tejido adiposo. Tráquea y bronquios principales permeables. Traqueocele en el aspecto posterolateral derecho. Leve dilatación de los bronquios para los segmentos basales. No se identifican imágenes de condensación ni nódulos sospechosos. Atelectasias subsegmentarias en lóbulo medio, língula y bibasales. Esqueleto torácico sin lesiones traumáticas ni infiltrativas evidentes. Cambios degenerativos en columna dorsal. Hernia hiatal por deslizamiento. En segmento visible en abdomen se identifica un quiste renal izquierdo de aspecto simple.
Impresión diagnóstica: Examen sin evidencia de tromboembolismo pulmonar. Ateromatosis aórtica y de vasos supraaórticos. Hernia hiatal por deslizamiento.